TC de tórax
Descripción de hallazgos: Foco de condensación en el segmento posterior del lóbulo superior derecho, gran parte del lóbulo inferior izquierdo y segmentos basales anterior y lateral del lóbulo inferior derecho. No se observa imagen sugerente de excavación. A izquierda se observa un derrame pleural laminar. El árbol traqueo bronquial principal se observa permeable. Linfonodos mediastínicos aumentados de tamaño, paratraqueales, posiblemente reactivos. Cámaras cardíacas aumentadas de tamaño. Abundantes calcificaciones en las paredes aórticas y en arterias coronarias.
Impresión: Imágenes compatibles con neumonia multifocal.